Tomografía computada de tórax

Hallazgos:
Se obtuvo adecuada representación del territorio de la arteria pulmonar, con inyección de contraste endovenoso. No se observó defectos sugerentes de tromboembolismo. Parénquima pulmonar muestra atelectasia de ambos lóbulos inferiores y segmentos posteriores de los superiores, pero sin imagen sugerente de infarto pulmonar. Derrame pleural bilateral de leve cuantía, mayor a izquierda, sin realce en las hojas pleurales. La aorta torácica de calibre normal. Corazón de tamaño normal y sin dilatación del ventrículo derecho. Sonda por esófago torácico con extremo distal dirigido al abdomen. No hay neumotórax ni neumomediastino. El tronco de la arteria pulmonar mide 30 mm. Elevación de ambos hemidiafragmas, mayor a derecha.

Impresión:
Sin evidencias de tromboembolismo pulmonar actual. Derrame pleural bilateral, con atelectasia pasiva asociada. Leve dilatación del tronco de la arteria pulmonar. Elevación diafragmática.